TC de tórax

Hallazgos:
Tráquea y bronquios principales permeables y de calibre normal. Alteración del parénquima pulmonar a expensas del enfisema centrolobulillar y múltiples áreas de enfisema paraseptal. En segmento superior de lóbulo inferior derecho se observa foco periférico de condensación de aproximadamente 12 mm, posiblemente inflamatorio. Nódulos pulmonares de 3 mm cada uno en segmentos apical del LSD y lingular superior. No se observa derrame pleural. Grandes vasos mediastínicos de calibre y trayecto conservados. La aorta ascendente mide 29 mm de diámetro mayor y la descendente aproximadamente 25 mm. El tronco de la arteria pulmonar mide 28 mm. dilatación de arterias bronquiales. Calcificación coronaria severa. Corazón de tamaño normal. Pericardio sin alteraciones evidentes. No se observa linfonodos mediastínicos aumentados de tamaño.

Impresión:
Nódulos pulmonares indeterminados. Enfisema pulmonar severo. Foco de aspecto inflamatorio del LID. Ateromatosis coronaria severa.